Descripción de hallazgos:
Examen con artefacto por movimiento, lo que deteriora la calidad de las imágenes, en este contexto: Cánula traqueal aproximadamente a 50 mm de la carina, con abundantes secreciones por sobre el balón. Ocupación por contenido endoluminal de todos los bronquios segmentarios basales del lóbulo inferior derecho y el del segmento basal posterior del lóbulo inferior izquierdo, con atelectasia completa del LID parcial del LII. Leve aumento de tamaño del foco de condensación cavitado del lóbulo superior derecho, con mayor proporción de contenido líquido respecto al previo. Han reaparecido focos de condensación adyacente a medial y nódulos centrolobulillares en el resto del mismo lóbulo. Foco de condensación medial del lóbulo medio de leve menor tamaño y el lateral estable. Engrosamiento septal liso de predominio superior y opacidades en vidrio esmerilado lado de predominio perihiliar. Aumento del derrame pleural bilateral, actualmente de leve-moderada cuantía. Catéter epicutáneo derecho con extremo distal actual en tronco encefálico. Resto de la vías venosas sin cambios. Adenopatías paratraqueales e hiliares derechas de hasta 11 mm y subcarinales de hasta 13 mm, de leve mayor tamaño. En porciones visibles del abdomen se observa leve ascitis, de mayor cuantía. Resto del examen no muestra otros cambios significativos.

Impresión diagnóstica:
Ocupación por contenido endoluminal de bronquios segmentarios basales especialmente a derecha, con atelectasia completa del LID y parcial del LII. Se han agregado signos de congestión intersticial asociado a aumento del derrame pleural bilateral. Foco de condensación cavitado del LSD de leve mayor de tamaño y predominio actual del componente líquido. Aparición de un foco de condensación adyacente y nódulos centrolobulillares en el mismo lóbulo. Foco de condensación del lóbulo medio de menor tamaño y el otro estable. Adenopatías mediastínicas, de leve mayor tamaño. Leve ascitis, de mayor cuantía. Resto sin cambios significativos que consignar.